Tomografía computada de tórax

Hallazgos:
Tráquea y bronquios principales permeables. No se observa nódulos pulmonares sospechosos. Pequeños nódulos calcificados bilaterales, benignos. Leve enfisema paraseptal de predominio en ambos ápices. Corazón de tamaño normal. No se observa derrame pericárdico. Grandes vasos mediastínicos de calibre normal. Placas de ateroma predominantemente hipodensas parietales en la aorta. No se observa linfonodos mediastínicos aumentados de tamaño. Nódulos tiroideos bilaterales hipodensos de hasta 7 mm a izquierda. Cambios degenerativos de la columna dorsal. Sin lesiones óseas de aspecto agresivo.

Impresión:
Leve enfisema pulmonar. Sin evidencias de diseminación intratorácica de su enfermedad de base. Nódulos tiroideos. Ateromatosis aórtica.